TC de tórax

Hallazgos:
Tráquea y bronquios principales permeables. No se observa focos de condensación pulmonar. Los pequeños nódulos y opacidades nodulares pulmonares bilaterales menores a 5 mm no han presentado variaciones significativas. La opacidad pulmonar focal subpleural del segmento basal lateral del lóbulo inferior derecho no ha variado significativamente, mide 7 x 17 mm (7 x 15 mm en el previo, medición en prono). Imagen quística en el segmento superior del lóbulo inferior derecho, sin cambios. Tenue opacidad en vidrio esmerilado en el segmento apicoposterior del lóbulo superior izquierdo. No se observa derrame pleural. Grandes vasos mediastínicos de trayecto calibre normales, permeables. Ateromatosis de la aorta descendente. Corazón de tamaño normal. Pericardio fino. No han aparecido adenopatías mediastínicas ni hiliares. Nódulos tiroideos derechos, sin cambios Reservorio de quimioterapia a derecha, sin variaciones. Pectus excavatum, sin cambios. Esclerosis del cuerpo vertebral T4, sin variaciones. No han aparecido otras lesiones óseas.

Impresión:
Mínimo aumento de tamaño de la opacidad subpleural del lóbulo inferior derecho. Tenue vidrio esmerilado en el lóbulo superior izquierdo, que puede ser de origen inflamatorio. Resto sin variaciones de relevancia que consignar.